TC de tórax
Hallazgos: Árbol traqueo-bronquial principal permeable. Pulmones sin imágenes de condensación ni nódulos mayores de 4 mm. Superficies pleurales y pericardio sin alteraciones. Corazón de tamaño normal. Grandes vasos mediastínicos de trayecto y calibre normales. El tronco de la arteria pulmonar mide 20mm. No se observan linfonodos mediastínicos aumentados de tamaño. Reservorio de quimioterapia en pared torácica anterior derecha con catéter con extremo en aurícula derecha. Prótesis y expansores mamarios bilaterales. Esqueleto torácico sin lesiones de aspecto agresivo.
Impresión: Examen sin signos de diseminación torácica de su primario conocido y sin cambios respecto a estudio previo.